Informe de TC de tórax

Hallazgos:
Tráquea y bronquios de calibre normal, permeables. No se observa focos de condensación. No se han agregado nódulos pulmonares sospechosos. Imagen nodular alargada con cola pleural basal anterior derecha de 3 mm, sin cambios. No se observa derrame pleural. Pericardio fino, sin alteraciones. Calcificaciones lineales pleurales apicales bilaterales, sin cambios. Corazón de tamaño normal. Leve dilatación de arterias bronquiales que nacen de la aorta descendente y mide menos de 4 mm. Ateromatosis aórtica y de troncos vasculares supraaórticos, sin cambios. Vena cava superior izquierda persistente y ausencia de la vena innominada. No se han agregado adenopatías en mediastino. Cambios quirúrgicos de esófago entero anastomosis. No se han agregado lesiones óseas de aspecto agresivo. Cambios degenerativos en columna dorsal y fractura consolidada clavicular derecha sin cambios. Resto sin nuevos hallazgos.

Impresión:
Examen sin evidencias de diseminación al tórax de primario conocido. Ateromatosis aórtica y de vasos supraaórticos. Leve dilatación de arterias bronquiales.